Informe de TC de tórax

Descripción de hallazgos:
Se obtiene contraste adecuado de la arteria pulmonar, sin embargo existen artefactos de movimiento en ambos pulmones, los que limitan la evaluación diagnóstica de este examen. El tronco de la arteria pulmonar se observa de calibre dentro de limites normales. No se observa defectos de llene sugerentes de trombo hasta ramas segmentarias. Derrame pleural bilateral de leve a moderada cuantía. Septos engrosados y aumento de grosor del intersticio axial, sugerente de congestión pulmonar. Imágenes de atelectasia pasiva en los lóbulos inferiores, en relación a los derrames pleurales. Cámaras cardíacas de tamaño dentro de rangos normales. No se observa derrame pericárdico. Placas ateromatosas en arco aórtico. Abundantes lesiones osteolíticas.

Impresión:
Examen negativo para tromboembolismo pulmonar (examen con limitaciones técnicas). Signos sugerentes de congestión pulmonar. Lesiones osteolíticas, compatibles con su diagnóstico de mieloma múltiple.